Tomografía computada de tórax

Descripción de hallazgos:
Árbol traqueo-bronquial principal permeable. Pulmones adecuadamente insuflados, sin imágenes de condensación ni nódulos sospechosos. Banda atelectásica subsegmentaria lingular. No se identifica derrame pleural ni neumotórax. Corazón de tamaño normal, sin derrame pericárdico. Grandes vasos mediastínicos de trayecto y calibre normales. No se observan linfonodos mediastínicos ni axilares aumentados de tamaño. Esqueleto torácico sin lesiones infiltrativas ni traumáticas. Hemangioma en cuerpo vertebral de T7. Tiroides parcialmente visualizada, aumentada de tamaño, de parénquima heterogéneo, con un nódulo hipodenso de 4 mm en el lóbulo derecho. Linfonodo submandibular izquierdo de 11 mm.

Impresión diagnóstica:
Bocio difuso.